Tomografía computada de tórax
Descripción de hallazgos: Vía aérea principal permeable, con secreciones en el lumen de la tráquea. Dilatación bronquial cilíndrica en los lóbulos inferiores, língula y lóbulo medio. No se observa focos de condensación. Leve enfisema paraseptal y trazas de enfisema centroacinar. Varios nódulos pulmonares subpleurales derechos, de hasta 7 mm, todos sin cambios. No se observa derrame pleural. Grandes vasos mediastínicos permeables y de calibre normal. Placas de ateroma parietales aórticas parcialmente calcificadas. Corazón de tamaño normal. Calcificaciones coronarias, sin derrame pericárdico. Pequeña hernia hiatal por deslizamiento. No se observaron adenopatías. Muy pequeños nódulos tiroideos hipodensos bilaterales. Reservorio subcutáneo pectoral derecho con extremo de catéter en vena cava superior. Sin lesiones óseas de carácter destructivo.
Impresión: Nódulos pulmonares derechos sin cambios. Bronquiectasias bilaterales. Enfisema pulmonar. Ateromatosis aortocoronaria. Hernia hiatal. Nódulos tiroideos.